DESCRIPCIÓN DE HALLAZGOS:
Se logra adecuado contraste a nivel de arteria pulmonar y ramas segmentarias. No se observan defectos de llene sugerentes de trombos. Aorta torácica permeable y de calibre conservado, con diámetro máximo de 38 mm en el cayado y con algunas placas de ateroma parietales calcificadas. Persiste hematoma intramural con menor grosor que en examen previo, y que se extiende desde el arco hasta la aorta descendente al menos hasta el nivel del hiato aórtico. Leve compromiso del origen de la arteria subclavia izquierda sin cambios y sin estenosis. Apareció pequeña úlcera de 2 mm de profundidad del aspecto superior del arco aórtico, inmediatamente distal a la emergencia de la subclavia izquierda. Pequeñas úlceras en la superficie anterior del hematoma de 2 mm, a nivel de la carina, sin cambios. Origen de los troncos arteriales principales permeables, de calibre normal. Corazón de tamaño conservado. Cámaras cardiacas de tamaño normal, sin desviación de septo y con relación VD/VI menor a 1. No se identifica derrame pericárdico. Linfonodos mediastínicos levemente aumentados de tamaño, más pequeños que en examen previo. No se observa derrame pleural ni neumotórax. Vía aérea central permeable. Bronquiectasias y cambios retráctiles en el lóbulo superior derecho sin cambios. Tenues opacidades irregulares y en vidrio esmerilado en la periferia de los lóbulos inferiores sin cambios.. Nódulo pulmonar calcificado en el lóbulo superior izquierdo, benigno. Nódulo subpleural de 4 mm en el segmento ápico-posterior del lóbulo superior izquierdo y nódulo de 6 mm en el segmento basal posterior del lóbulo inferior izquierdo, sin cambios..

IMPRESIÓN:
Hematoma intramural aórtico tipo B de Stanford con reabsorción parcial del hematoma parietal, sin signos de complicación. Pequeñas úlceraciones de la pared aórtica. Se sugiere control. Resto sin variaciones.